Tomografía computada de tórax
Descripción de hallazgos: Árbol traqueo-bronquial principal permeable. Pulmones sin imágenes de condensación ni nódulos. Presenta bandas parenquimatosas retráctiles en relación con material de sutura en la cisura mayor derecha, lóbulo superior derecho y lóbulo inferior izquierdo de aspecto postquirúrgico. No se identifica derrame pleural. Pericardio sin alteraciones. Corazón de tamaño normal. Grandes vasos mediastínicos de trayecto y calibre normales. Placas de ateroma parcialmente calcificadas aórticas. No se observa linfonodos mediastínicos aumentados de tamaño. Esqueleto torácico sin lesiones destructivas. Secuela de fractura del noveno arco costal posterior derecho.
Impresión: Cambios postquirúrgicos pulmonares bilaterales. No se evidencia signos de diseminación intratorácica actual.